TOMOGRAFÍA COMPUTADA DE TÓRAX
ANTECEDENTES: Neoplasia de colon etapa IV en quimioterapia. Comparación: Tomografía del 7 de agosto de 2019.
HALLAZGOS: Vía aérea permeable y de calibre normal Persisten los nódulos pulmonares sin cambios de morfología ni tamaño al comparar con el estudio anterior, el mayor de ellos se ubica en el segmento basal anterior derecho, mide 6 mm (imagen 165). Uno de ellos excavado en el lóbulo inferior izquierdo es de menor tamaño actualmente sin cavitación, mide 3 mm y medía 5 mm (imagen 162). No han aparecido otros nódulos. Pleura normal. Aorta de trayecto y calibre conservado. Vía venosa en vena cava superior. Arteria pulmonar de calibre normal. Corazón aumentado de tamaño. Cicatriz isquémica apical en el VI. Linfonodos mediastínicos e hiliares de tamaño normal. Esófago sin lesiones. Estructura ósea sin lesiones destructivas o infiltrativas. Partes blandas de la pared torácica sin hallazgos.
IMPRESIÓN: Nódulos pulmonares sin cambios, excepto por la disminución de tamaño de un nódulo del lóbulo inferior izquierdo.